Tomografía computada de tórax
Hallazgos: Vía aérea principal permeable. Tubo traqueal a 65 mm de la carina. Secreciones en bronquio fuente derecho. Engrosamiento difuso de las paredes bronquiales e impactaciones mucosas en la vía aérea distal de los lóbulos inferiores. Leve enfisema centrolobulillar y paraseptal. Atelectasias de los segmentos basales posteriores de los lóbulos inferiores, con una pequeña área con menor captación del medio de contraste en el segmento basal posterior del lóbulo inferior izquierdo. Leve derrame pleural bilateral. Grandes vasos mediastínicos de calibre y trayecto conservado. Ateromatosis calcificada aórtica y de vasos supraaórticos. Corazón de tamaño normal. Ateromatosis calcificada de vasos coronarios. Derrame pericárdico laminar. Calcificaciones en los velos de la válvula aórtica. No se identifica adenopatías hiliares ni mediastínicas. Sonda de alimentación cursando por esófago, avanzada a estómago. Esqueleto sin lesiones infiltrativas. Cambios postquirúrgicos cervicales posteriores. Catéter central derecho con extremo distal en vena braquiocefálica derecha.
Impresión diagnóstica: Atelectasia de los lóbulos inferiores, con signos de ocupación bronquial por secreciones. Pequeña área hipodensa en el segmento basal posterior del lóbulo inferior izquierdo, que podría corresponder a condensación. Leve enfisema pulmonar. Leve derrame pleural bilateral. Tubo traqueal en posición alta.